Informe de TC de tórax
Hallazgos: Análisis Coronario. La medición del calcio coronario es de 3.2 UA. , hay placa en la arteria descendente anterior proximal. Ajustado por edad y sexo corresponde al percentil 2. Árbol tráqueo-bronquial principal permeable. Aorta elongada, con calcificaciones parietales, de calibre normal. Dilatación del tronco de la arteria pulmonar, mide hasta 32 mm en su eje mayor. Pulmones bien insuflados, sin imágenes de condensación. Pequeñas áreas parcheadas de vidrio esmerilado de carácter inespécífico. Banda atelectásica en el LSD. Nódulos pulmonares calcificados bilaterales, el mayor de ellos de 6 mm en el segmento anterior del LID. No se observa derrame pleural. No se observa linfonodos mediastínicos aumentados de tamaño. Corazón de tamaño normal. No se observa derrame pericárdico. Imágenes quísticas renales bilaterales, de hasta 6 cms.
Impresión: Índice de Agatston de 3.2 UA. Dilatación del tronco de la arteria pulmonar. Nódulos pulmonares calcificados, de aspecto benigno. Quistes renales bilaterales.